Informe de TC de tórax

Hallazgos:
Arbol traqueobronquial principal permeable. Hay acúmulos mucosos que se modifican luego de la tos. Parénquima pulmonar sin imágenes de condensación. Algunas finas bandas atelectásicas a nivel de lóbulo inferior izquierdo. Grandes vasos mediastínicos de calibre y trayecto conservado. Linfonodos paratraqueales derechos de hasta 12 mm de diámetro menor. Corazón de tamaño normal. Superficies pleurales y pericárdicas sin alteraciones. No se observa derrame pleural. Esqueleto torácico sin lesiones.

Impresión:
Examen sin hallazgos sugerentes de diseminación secundaria en el tórax.